Tomografía computada de tórax

Descripción de hallazgos:
Árbol traqueo bronquial principal permeable. No se observa imágenes de condensación. Nódulo pulmonar calcificado de 4 mm en la língula (imagen 120) sin cambios. No se observan nuevos nódulos. Superficies pleurales y pericardio, sin alteraciones. Corazón de tamaño normal. Grandes vasos mediastínicos de trayecto y calibre conservados. No se observa adenopatías mediastínicas. Esqueleto torácico sin lesiones óseas traumáticas ni destructivas evidentes. Reservorio de quimioterapia en región pectoral derecha, con extremo distal en aurícula derecha.

Impresión:
Examen sin cambios respecto a estudio previo.